Descripción de hallazgos:
Árbol tráqueo bronquial principal permeable. Leve dilatación bronquiolar en el segmento apicoposterior del lóbulo superior izquierdo, con algunos tapones mucosos. En el segmento apicoposterior de lóbulo superior izquierdo se observa dos nódulos de bordes irregulares, que producen retracción del parénquima adyacente, de 8 mm de diámetro (imagen 48/303) y de 9 mm (imagen 75/303). Engrosamientos pleuropulmonares apicales, de predominio a izquierda. Atelectasias lineales subpleurales basales derechas. Superficie pleural y pericardio sin alteraciones. Corazón de tamaño normal. Grandes vasos mediastínicos de calibre y trayecto conservado. Placas de ateroma calcificadas aórticas y en la emergencia de la arteria carótida común izquierda. Dilatación de arterias bronquiales, que emergen desde el arco aórtico distal, hasta 2,8 mm y se dirigen principalmente al hilio izquierdo. Linfonodo paratraqueal derecho de 8 mm. No se observa adenopatías mediastínicas. Hernia hiatal por deslizamiento. Esqueleto torácico sin lesiones traumáticas ni infiltrativas evidentes. Calcificaciones gruesas en ambas mamas.

Impresión:
Nódulos pulmonares apicales izquierdos, de naturaleza indeterminada. Ateromatosis aórtica y de vasos supraaórticos. Hernia hiatal.